TC de tórax
Hallazgos: Árbol traqueo-bronquial principal permeable. Enfermedad pulmonar intersticial difusa fibrosa , con opacidades difusas reticulares intra e inter lobulillares y opacidades en vidrio esmerilado asociada a signos de fibrosis determinado por panal, bronquiectasias y bronquiolectasias de tracción de predominio subpleural y basal. Masa pulmonar cavitada en segmento basal lateral del lóbulo inferior derecho de 54 x 53 x 40 mm con al menos cinco nódulos sólidos en el mismo lóbulo, tres en relación a su aspecto anterior y lateral de hasta 12 mm, la mas lateral presenta pequeña cavitación, el resto de lesiones de ubicación basal lateral y posterior derecha de hasta de 15 mm. Masas redondeadas hipodensas hiliares derechas de hasta 35 mm y subcarinal de 58 x 35 mm que impresionan corresponder a conglomerado adenopaticos con necrososis central. Adenopatías pre vasculares, para traqueales, para aórticas derechas de hasta 24 mm. de diámetro menor. Adenopatia supraortica por delante del tronco venoso izquierdo de 10 mm. Corazón de tamaño normal Ateromatosis calcica de arterias coronarias. Grandes vasos mediastínicos de trayecto y calibre normales, con extensas placas de ateroma calcificadas en vasos supra aórticos y arco aórtico. Esqueleto torácico sin lesiones. Incidentalmente en cortes abdominales se observan algunas adenopatías en relación al tronco celiaco de hasta 13 mm. de diámetro menor.
Impresión: Masa pulmonar cavitada basal derecha de aspecto neoplásico, con nódulos en el mismo lóbulo sugerentes de implantes secundarios. Adenopatías mediastinicas y conglomerados adenopaticos de aspecto necrotico hiliares derechos y subcarinal. Enfermedad pulmonar intersticial fibrosa de patrón consistente con UIP.